HALLAZGOS: Examen con artefacto de movimiento e hipoinsuflación. Ascenso del hemidiafragma derecho. Se obtiene adecuada opacificación de la arteria pulmonar y sus ramas principales, no identificando defectos de llene en el árbol arterial pulmonar evaluable compatibles con trombos. Tronco de la arteria pulmonar de 30 mm de diámetro. Leve dilatación del VD y de la aurícula izquierda. Calcificaciones en vasos coronarios. Aorta torácica ascendente y arco aórtico de calibre conservado. Leve dilatación y elongación del segmento proximal de la aorta torácica descendente que mide hasta 33 mm. Presentan leve moderada ateromatosis parcialmente calcificada. Troncos vasculares supraaórticos de configuración habitual, permeables y de calibre conservado. Carótida común izquierda y subclavia izquierda desplazados por bocio intratorácico. Adenopatía hiliar izquierda de 11 mm. No identifico otros linfonodos mediastínicos aumentados de tamaño. Leve derrame pleural bilateral. Pericardio sin derrame significativo. Tráquea permeable. Tubo traqueal a 26 mm de la carina, situación baja. Bronquio fuente izquierdo permeable y bronquios segmentario principales. Stent traqueal en bronquio interlobar derecho, con contenido con nivel líquido aéreo que ocupa su lumen y posteriormente se obstruye hacia distal. Se asocia atelectasia completa del lóbulo inferior derecho y del lóbulo medio. Pulmones sin imágenes de condensación ni nódulos sospechosos. Leve engrosamiento liso de los septos y algunas opacidades en vidrio esmerilado de predominio perihiliar, de aspecto congestivo. Bandas atelectásicas bilaterales. Esqueleto torácico sin lesiones agresivas evidentes. Fractura con aplastamiento de los cuerpos vertebrales T5 y L1. Glándula tiroides marcadamente aumentada de tamaño, principalmente a expensas del lóbulo tiroideo izquierdo, que muestra extensión intra torácica hacia el mediastino anterior, con nódulos tiroideos hipodensos, uno a izquierda de gran tamaño y con pequeñas calcificaciones que mide 47 mm. Vía venosa yugular izquierda, con extremo distal del catéter en vena innominada. Lesión de estirpe lipomatosa de la pared toracoabdominal derecha de 60 mm.
IMPRESIÓN DIAGNÓSTICA: Examen sin evidencias de tromboembolismo pulmonar. Signos de congestión pulmonar. Contenido líquido endoluminal en stent bronquial con obstrucción distal, asociado a atelectasia lobar inferior derecha y del lóbulo medio. Cardiomegalia. Ateromatosis aortocoronaria y de vasos supraaórticos, con leve dilatación de la aorta descendente. Leve derrame pleural bilateral. Bocio nodular con extensión intratorácica que se sugiere evaluar con ecografía.